TC de tórax

Hallazgos:
Árbol traqueo-bronquial principal permeable. Al compromiso intersticial pulmonar heterogéneo bilateral con gradiente ápico-basal, caracterizado por opacidades reticulares, bronquiectasias y bronquiolectasias por tracción e incipiente panalización. Se han agregado imágenes en vidrio esmerilado difusas asociadas a engrosamiento septal liso de predominio en el LSI y LM, sugerentes de un proceso agudo sobreagregado. También han aparecido múltiples condensaciones nodulares periféricas bilaterales de predominio en los segmentos posteriores y los lóbulos inferiores de hasta 10 mm. Hidroneumotórax derecho leve y derrame pleural izquierdo, también de leve cuantía. El catéter de drenaje pleural tipo pigtail derecho presenta su extremo distal en el espesor de la pared torácica, fuera de la cavidad pleural. Corazón de tamaño normal. Ateromatosis coronaria. Grandes vasos mediastínicos de trayecto normal. Tronco de la arteria pulmonar aumentado de calibre hasta 34 mm de diámetro, sin variaciones. Han aumentado de tamaño los numerosos linfonodos mediastínicos, hiliares bilaterales y retrocrurales, algunos de ellos conformando conglomerados. A modo de ejemplo las adenopatías subcarinales han aumentado de 17 a 27 mm. Las adenopatías cervicales inferiores bilaterales también han aumentado de tamaño, a derecha miden hasta 21 mm (previamente 16 mm). Esqueleto óseo torácico sin lesiones infiltrativas evidentes. Secuela traumática del arco anterior de la 3era costilla derecha. Costilla cervical izquierda. Hernia hiatal por deslizamiento.

Impresión:
Enfermedad pulmonar intersticial difusa fibrótica con patrón de UIP. Extenso compromiso pulmonar alveolar e intersticial bilateral sobreagregado, que puede estar en contexto del diagnóstico de referencia de sobreinfección viral. Progresión del compromiso adenopático mediastínico, hiliar y cervical inferior, actualmente conformando conglomerados, en el mismo contexto. Derrame pleural izquierdo e hidroneumotórax derecho, de leve cuantía. Drenaje tipo pigtail fuera de la cavidad pleural derecha. Resto del examen sin cambios significativos.